TC de tórax
Hallazgos: Tráquea permeable, con tubo bien ubicado a 40 mm de la carina. Similar cuantía de las múltiples condensaciones de ambos lóbulos inferiores, las que se observan más disgregadas. En los lóbulos superiores se observa aumento de las condensaciones de distribución principalmente perihiliares y se han agregado focos de vidrio esmerilado bilaterales predominantemente en las regiones anterosuperiores, previamente respetadas, y en los segmentos apical y apicoposterior de los lóbulos derecho e izquierdo respectivamente. Persisten los nódulos y engrosamiento septal en las porciones valorables del parénquima, los que se observan de mayor tamaño. Hay disminución de calibre de los bronquios principales y mayor permeabilización de los bronquios segmentarios basales posterior y lateral del lóbulo inferior derechos, persistiendo la ocupación completa por contenido hipodenso de bronquios segmentarios basales izquierdos del LII. Ya no se observa derrame pleural derecha y ha aumentado levemente a izquierda. Grandes vasos mediastínicos de calibre conservado. Catéter venoso central y catéter PICCline derechos con extremo distal en vena cava superior. Corazón de tamaño normal, no se observa derrame pericárdico. Adenopatías mediastínicas y axilares de similar distribución. Aumento de tamaño de las adenopatías axilares. Sonda enteral avanzada a estómago. Fracturas costales anteriores derechas, con signos de consolidación en evolución. No se observa lesiones óseas destructivas.
Impresión: Aumento de las condensaciones bilaterales con aparición de áreas de vidrio esmerilado, compatible con neumonía multifocal. No es posible descartar un síndrome de reconstitución inmune dado los antecedentes clínicos, parece menos probable que corresponda un sarcoma de Kaposi pulmonar. Leve derrame pleural izquierdo. Aumento de tamaño de las adenopatías axilares. Resto sin cambios significativos.